TOMOGRAFÍA COMPUTADA DE TÓRAX
HALLAZGOS: Árbol traqueo-bronquial principal permeable. Pulmones insuflados normalmente, no se observan condensaciones pulmonares. Granuloma calcificado de 5 mm en el lóbulo superior derecho. No se identifican nódulos pulmonares sospechosos. Superficies pleurales y pericardio sin alteraciones. Grandes vasos mediastinicos de tamaño y trayecto normales. Vía venosa con extremo en la aurícula derecha. Corazón de tamaño normal. Linfonodos hiliares y mediastínicos de tamaño normal. Esqueleto torácico sin lesiones.
IMPRESIÓN: Examen sin hallazgos sugerentes de diseminación en el tórax.